TC DE TÓRAX
HALLAZGOS: Árbol tráqueo-bronquial principal permeable. Grandes vasos mediastínicos de trayecto y calibre normal. Calcificaciones parietales arco aortico y aorta descendente. Calcificaciones parietales arteria subclavia izquierda, arteria braquiocefàlica y válvula aórtica. Pulmones bien insuflados. Se observa alteración en vía aérea, con engrosamiento de paredes bronquiales, presencia de bronquiectasias e impactación mucosa. Algunas imágenes en árbol en brote. Leve enfisema centrolobulillar. Se observan además algunos nódulos en parénquima pulmonar: - Nódulo sólido de 5 mm en lóbulo superior derecho segmento apical. - Nódulo sólido de 5mm lóbulo superior derecho segmento posterior. No se observa derrame pleural, focos de engrosamiento pleural parcialmente calcificado en relacion a segmento lingular inferior. Múltiples ganglios en mediastino, de tamaño normal. Corazón de tamaño normal. Hernia hiatal con ascenso de estómago en cavidad torácica. Calcificación de la cola del páncreas única. Osteofitos en columna dorsal.
IMPRESIÓN: - Enfermedad de la vía aérea caracterizada por engrosamiento bronquial, impactación mucosa y bronquiectasias. - Hernia hiatal. - Enfisema centrolobulillar leve. - Nódulos pulmonares de aspecto indeterminado. -